Tomografía computada de tórax

Hallazgos:
Pulmones hipoinsuflados. Artefacto de movimiento respiratorio. Vía aérea principal permeable. No se observan focos de condensación. Nódulo calcificado de 3 mm en el segmento medial del lóbulo medio (imagen 174), benigno. Opacidades peribroncovasculares en el lóbulo inferior izquierdo, predominantemente en el segmento basal posterior. No se observa derrame pleural ni pericárdico. Corazón de tamaño normal. Ateromatosis coronaria. Grandes vasos mediastínicos de calibre normal. Ateromatosis aórtica y de vasos supraaórticos. No se observan linfonodos mayores de 10 mm. No se identifican lesiones óseas de aspecto agresivo. Fracturas antiguas del aspecto anterior de la tercera, cuarta y quinta costillas izquierdas. Catéter epicutáneo derecho con extremo distal en la vena cava superior. Sonda enteral con extremo distal en el bulbo duodenal.

Impresión diagnóstica:
Opacidades peribroncovasculares en el lóbulo inferior izquierdo, inespecíficas, pueden corresponder a bronquiolitis infecciosa. Ateromatosis aortocoronaria y de vasos supraaórticos.